TOMOGRAFÍA COMPUTADA DE TÓRAX
HALLAZGOS: Árbol traqueo bronquial permeable. Pulmones adecuadamente insuflados, con leve disminución de volumen a izquierda, debido a puente óseo costal en el arco lateral que une la sexta y séptima costilla. Se observa infiltrado reticular de predominio basal y cortical asociado a panal en ambas bases, y bronquiectasias por tracción, en forma bilateral, algo mayor a izquierda. No se observan imágenes de condensación ni nódulos. No se observa linfonodos mediastínicos aumentados de tamaño. Corazón de tamaño normal. Grandes vasos mediastínicos de trayecto y calibre normal. Ateromatosis cálcica aortica y coronaria. Superficie pleural y pericárdica de aspecto conservado. Incidentalmente se observa probable adenopatía calcificada en el ligamento gastro esplénico.
IMPRESIÓN: Enfermedad pulmonar difusa fibrosa de patrón consistente con UIP. Puente óseo costal izquierdo, que determina leve disminución del volumen pulmonar. Ateromatosis aorto coronaria.